Hallazgos:
Tráquea y bronquios fuentes permeables. Engrosamiento de las paredes bronquiales, mayor en lóbulos inferiores, asociado a fenómenos de impactación mucosa bilaterales. Disminución de calibre de los bronquios para el lóbulo medio e inferior derecho, los que se encuentran permeables. Pequeño foco de condensación periférico basal derecho. Extenso enfisema centrolobulillar y paraseptal de predominio en lóbulos superiores. Nódulo de 5 mm en el segmento apical del lóbulo superior derecho , con calcificación central y especulado, sin cambios respecto a examen previo. Algunos nódulos pulmonares bilaterales menores de 4 mm. Leve derrame pleural derecho de menor cuantía que en examen previo. Grandes vasos de trayecto y calibre normales. Calcificaciones parietales aórticas. Corazón de tamaño normal. Calcificaciones en plano valvular aórtico. No se observa linfonodos mediastínicos mayores de 10 mm. Nódulos hipodensos tiroideos bilaterales de hasta 4.5 mm, uno de ellos calcificado. Nódulo hipodenso suprarrenal izquierdo de 9 mm, estable en tamaño.

Impresión:
Nódulos pulmonares bilaterales de naturaleza indeterminada, sin cambios. Enfisema pulmonar. Signos de enfermedad de la vía aérea. Leve derrame pleural derecho de menor cuantía. Foco de condensación periférico basal derecho. Ateromatosis cálcica aórtica. Valvulopatía aórtica. Nódulos tiroideos bilaterales y nódulo suprarrenal izquierdo.